Hallazgos: Se observa adecuada opacificación de la arteria pulmonar y sus ramas. No se observan los defectos de llene en las estructuras vasculares arteriales visualizadas previamente, ni tampoco nuevas imágenes sugerentes de trombos. El tronco de la arteria pulmonar presenta 19 mm de diámetro, menor que en estudio previo. Restantes vasos mediastínicos sin alteraciones. Las cámaras cardiacas se encuentran de tamaño normal, con relación VD/VI menor a 1. No se observa derrame pericárdico. No se visualizan focos de condensación. No se observan adenopatías mediastínicas, hiliares ni parietales. Elementos de osteosíntesis en columna dorsal, sin cambios.
Impresión: Examen sin evidencia de tromboembolismo pulmonar.